TC DE TÓRAX

HALLAZGOS:
La lesión pulmonar basal izquierda con cambios quísticos persiste sin variaciones. Pequeño nódulo basal izquierdo de 2 - 3 mm también sin cambios. No se observan otros nódulos. No se observa derrame pleural. Aorta torácica y arteria pulmonar de calibre conservado. Corazón de tamaño normal. No se observan adenopatías hiliares o mediastínicas. Pequeños nódulos tiroideos. Estructura ósea sin lesiones destructivas o infiltrativas. Foco enostosis en la cabeza humeral derecha.

IMPRESIÓN:
Examen sin cambios al comparar con estudio anterior.